Descripción de hallazgos: Examen técnicamente adecuado, con buena opacificación de la arteria pulmonar y sus ramas. No se observa defectos de llenado sugerentes de trombos. Tronco de la arteria pulmonar mide 29 mm. Ateromatosis aortica, de vasos supraaórticos y coronarias. Cámaras cardíacas de tamaño normal, con relación ventricular conservada. Persiste moderado derrame pericárdico. No se observan linfonodos mediastínicos mayores de 10 mm. En el presente estudio no se visualiza el nódulo mediastínico descrito previamente. Moderado derrame pleural izquierdo con componente cisural y actualmente loculado, con densidad líquida. No se observa derrame pleural derecho. Árbol traque-bronquial principal permeable. Resolución de las opacidades parcheadas periféricas en vidrio esmerilado. No han aparecido focos de condensación ni nódulos sospechosos. Persisten las atelectasias del LII y atelectasia segmentaria anterior del LID y lingular inferior. En el esqueleto torácico no se observan lesiones de aspecto agresivo. Cambios degenerativos en columna cervicodorsal. Resto sin cambios.
Impresión: Examen sin evidencia de tromboembolismo pulmonar. Moderado derrame pleural izquierdo, actualmente loculado. Moderado derrame pericárdico. Resolución de las opacidades bilaterales en vidrio esmerilado presentes en estudio previo. Ateromatosis aórtica, de vasos supraaórticos y coronarias. Resto sin cambios.